Hallazgos:
Examen técnicamente adecuado, con buena opacificación de la arteria pulmonar y sus ramas. Se observan múltiples defectos de llene en el árbol arterial pulmonar, el mayor en la rama principal izquierda, que se extiende hacia distal comprometiendo la rama para el segmento anterior del LSI, ramas para los segmentos lingulares y para el segmento basal posterior del lóbulo inferior izquierdo. A derecha se observa otros defectos de llene en las ramas para los segmentos posterior y anterior del LSD. Tronco de la arteria pulmonar de 25 mm de diámetro. Cámaras cardíacas de tamaño conservado, con relación VD/VI menor a 1. Grandes vasos mediastínicos de calibre normales. No se observan linfonodos mediastínicos aumentados de tamaño. Superficies pleurales y pericardio sin alteraciones. Vía aérea central permeable. No se observan imágenes de condensación. Opacidades reticulares periféricas, en zonas de declive, posiblemente hipoventilatorias. Esqueleto torácico sin lesiones de carácter destructivo.

Impresión:
Tromboembolismo pulmonar de aspecto reciente, sin signos de sobrecarga de cavidades derechas.